Hallazgos: Aorta torácica elongada, con abundantes placas de ateroma, algunas calcificadas. No se observa signos de hematoma mural ni disección. Medidas de la aorta: Segmento Medida (mm) Anillo valvular aórtico 25 Porción sinusal 34 Unión sino-tubular 32 Aorta ascendente proximal 28 Arco aórtico transverso 27 Istmo 27 Aorta descendente proximal 37 Aorta descendente media 34 Aorta infradiafragmática 27 Troncos arteriales supraaórticos permeables. Tronco de la arteria pulmonar de 22 mm de diámetro. Corazón de tamaño normal. Válvula aórtica con gruesas calcificaciones en sus comisuras. Calcificaciones en arterias coronarias. Linfonodos mediastínicos de tamaño normal. No se observa derrame pleural ni pericárdico. Árbol traqueo-bronquial principal permeable. Pulmones adecuadamente insuflados, sin imágenes de condensación ni nódulos. Fractura esternal antigua consolidada.
Impresión: Dilatación de la aorta descendente. Ateromatosis aórtica y coronaria. Calcificaciones de en la válvula aórtica